TOMOGRAFÍA COMPUTADA DE TÓRAX
DESCRIPCIÓN DE HALLAZGOS: Árbol traqueo-bronquial principal permeable. Bronquiectasias varicosas focales en el segmento lateral del lóbulo medio. No se observan imágenes de condensación. Nódulo pulmonar subpleural de 3 mm en el segmento basal lateral del lóbulo inferior derecho (imagen 189). Escasos cambios fibrosos apicales derechos inespecíficos. No se observa derrame pleural ni pericárdico. Corazón de tamaño normal. Grandes vasos mediastínicos de trayecto y calibre normales. Leve ateromatosis aórtica calcificada Adenopatía periesofágica superior de 11 mm. Linfonodo calcificado hiliar derecho. Esqueleto torácico sin lesiones traumáticas ni destructivas. Engrosamiento parietal irregular del antro gástrico, compatible con diagnóstico referencia, asociado a dilatación del tercio medio e inferior del esófago. Hernia hiatal por deslizamiento de tamaño moderado con ascenso del fondo gástrico y la unión gastroesofágica.
IMPRESIÓN: Adenopatía periesofágica superior. Nódulo pulmonar subpleural de aspecto inespecífico. Bronquiectasias focales del lóbulo medio, probablemente de origen post infeccioso.